Informe de TC de tórax
Descripción de hallazgos: Árbol traqueo-bronquial principal permeable. Pulmones sin imágenes de condensación. Se observa un nódulo sólido, en el segmento anteromedial del lóbulo inferior izquierdo de 5 mm (imagen 284), estable en comparación con TC de abdomen de febrero de 2017. Superficies pleurales y pericardio sin alteraciones. Corazón de tamaño normal. Grandes vasos mediastínicos de calibre y trayecto normales. Ateromatosis cálcica de la aorta. No se observan linfonodos mayores de 10 mm. Leve espondilosis dorsal. Esqueleto torácico sin lesiones traumáticas ni infiltrativas. Bocio multinodular.
Impresión: Nódulo pulmonar izquierdo estable. Ateromatosis cálcica aórtica.